TC de tórax
Descripción de hallazgos: Tubo traqueal bien posicionado. Pulmones poco insuflados. Nódulo cavitado, espiculado, de 3,1 cm en el segmento anterior del lóbulo superior derecho. Esta imagen nodular descrita no era evidente en tomografía previa. Compromiso pulmonar difuso caracterizado por engrosamiento de los segmentos interlobulillares, opacidades en vidrio esmerilado y pequeños focos de consolidación parcheados en ambos campos, sin variación significativa respecto a control previo. Derrame pleural bilateral de moderada cuantía, sin signos de encapsulamiento. Atelectasia pasiva con bronquios permeables de los segmentos basales de ambos lóbulos inferiores en relación al derrame. Corazón de tamaño normal, presentando una imagen hipodensa que podría corresponder a un trombo en la región apical del ventrículo izquierdo. Arteria pulmonar de calibre conservado. Ganglios mediastínicos aumentados de tamaño, en ubicación paratraqueal y subcarinal. Ocupación parcial por material hipodenso compatible con secreciones en bronquio derecho. Moderado derrame pericárdico, de distribución hacia anterior. No ha variado en forma significativa el compromiso difuso del esqueleto torácico.
Impresión: Nódulo cavitado en el lóbulo superior derecho, el contexto del paciente plantea en relación de origen infeccioso, que pudiera corresponder a émbolo séptico o bien infección por hongo angio-invasivo. Alteración pulmonar difusa con patrón de neumonía organizada, sin variación. Derrame pleural bilateral moderado. Derrame pericárdico leve. Imagen hipodensa, posiblemente un trombo, en la región apical del ventrículo izquierdo. Alteración esquelética difusa de aspecto neoplásico.